HALLAZGOS:
Tráquea y árbol bronquial principal permeable. No se observan focos de condensación. Pequeño nódulo de 3 mm, en el plano cisural menor (Imagen 95), posiblemente un linfonodo. Pleura normal. Corazón de tamaño normal. No se observa derrame pericárdico. Grandes vasos mediastínicos de calibre y trayecto conservado. El tronco de la arteria pulmonar mide 21 mm. Ateromatosis calcificada del arco aórtico. No se observan linfonodos mediastínico aumentados de tamaño. Esófago sin alteraciones. Espondilosis y osteocondrosis de la columna dorsal. Esqueleto torácico sin lesiones de aspecto agresivo. Pared torácica sin alteraciones.

IMPRESIÓN DIAGNÓSTICA:
Pequeño nódulo derecho de aspecto benigno. Ateromatosis aórtica.